Tomografía computada de tórax

Hallazgos:
Vía aérea principal permeable. Persiste de la atelectasia y condensación del segmento basal anterior del lóbulo inferior derecho, de similar tamaño y densidad que en estudio previo. Los focos de relleno alveolar nodulares peribroncovasculares del segmento del anterior del lóbulo superior izquierdo conocidos, marginados por vidrio esmerilado y con leve dilatación bronquiolar, impresionan de discreto menor tamaño. Las otras opacidades nodulares peribroncovasculares más pequeñas, en los segmentos apical del lóbulo superior derecho y basal anteromedial y superior del lóbulo inferior izquierdo, no muestran cambios significativos. No ha aparecido derrame pleural ni pericárdico. Grandes vasos del mediastino de calibre normal. Corazón de tamaño normal. No se observan adenopatías mediastínicas ni hiliares. Algunos linfonodos prevasculares de hasta 6 mm. Resto del estudio sin nuevos hallazgos de relevancia que consignar.

Impresión:
Focos de relleno alveolar conocidos del lóbulo superior derecho, de leve menor tamaño. Restantes focos de condensación y opacidades nodulares, sin cambios significativos. No han aparecido nuevos imágenes de condensación.